Informe de TC de tórax

Hallazgos:
Árbol traqueo-bronquial principal permeable. Pulmones hipoinsuflados, pequeños focos de condensación parcheada peribroncovascular en el segmento lateral del lóbulo medio y en el segmento inferior de la língula. Atelectasias en banda en los segmentos basales de ambos lóbulos inferiores, lóbulo medio y en la língula. No se identifican nódulos pulmonares mayores de 5 mm de diámetro de aspecto sospechoso. Mínimo derrame pleural bilateral. No se reconoce derrame pericárdico. Corazón de tamaño aumentado. Ateromatosis aórticoa y de arterias coronarias. Grandes vasos mediastínicos de trayecto y calibre normales. Tronco arteria pulmonar de 28 mm de diámetro No se observan linfonodos mediastínicos aumentados de tamaño. Esqueleto torácico sin lesiones con cambios degenerativos, sin lesiones óseas traumáticas ni destructivas. Ginecomastia bilateral.

Impresión:
Pequeños focos de condensación pulmonar peribroncovascular compatible con neumonía en el lóbulo medio y língula. Mínimo derrame pleural bilateral. Cardiomegalia. Leve ateromatosis aórtica y de arterias coronarias.